Hallazgos:
Árbol traqueo-bronquial principal permeable. Pulmones sin imágenes de condensación ni nódulos sospechosos. Atelectasias bibasales en la língula. Han aparecido algunas pequeñas opacidades alveolares peribroncovasculares en vidrio esmerilado en el lóbulo superior derecho, que determina leve retracción bronquiolar. Superficies pleurales sin alteraciones. Corazón de tamaño aumentado, con dilatación del VI. Relación VD/VI menor a uno. Severo derrame pericárdico de densidad hemática con aparente salida de medio de contraste hacia el pericardio, adyacente a electrodo en la región apical del ventrículo derecho. DAI en región pectoral izquierda con electrodos a nivel de aurícula y ventrículo derecho. Grandes vasos mediastínicos de trayecto y calibre normales. Tronco de la arteria pulmonar mide 25 mm. Ateromatosis aortica y arterias coronarias. Stent en arteria coronaria DA. No se observa linfonodos mediastínicos aumentados de tamaño. Esqueleto torácico sin lesiones traumáticas ni infiltrativas evidentes.

Impresión diagnóstica:
Severo hemopericardio sugerente de perforación miocárdica, con aparente sangrado activo adyacente a electrodo ventricular derecho. Ateromatosis aortocoronaria. Atelectasias bibasales.